Tomografía computada de tórax
Antecedentes clínicos: TVP distal derecha. Obs tromboembolismo pulmonar.
Hallazgos: En el territorio vascular pulmonar no se observan defectos de llene que sugieran trombos. El tronco de la arteria pulmonar aumentada de calibre, mide 32 mm. Corazón aumentado de tamaño a expensas del VI. La relación VD - VI es menor de 1. Aorta torácica de trayecto y calibre conservado. Aterosclerosis aórtica y coronaria. Linfonodos hiliares y mediastínicos de tamaño normal. Engrosamiento difuso de septos interlobulillares y de paredes bronquiales bilateral de contorno liso. Algunas opacidades nodulares periféricas centrolobulillares. No se observa derrame pleural. Estructura ósea sin lesiones destructivas o infiltrativas.
Impresión: Examen sin hallazgos sugerentes de tromboembolismo pulmonar. Edema pulmonar intersticial. Cardiomegalia. Aumento de calibre de la arteria pulmonar.